Informe de TC de tórax

Hallazgos:
Árbol traqueo-bronquial principal permeable. Condensación/ atelectasia paramediastinica comprometiendo segmento anterior del LSD, segmento medial del LM. Condensación y atelectasia del segmento superior del LID y segmento basal lateral y posterior. Nódulo poligonal de 4 mm en el LM, con aspecto de linfonodo intrapulmonar (imagen 137). No se observan nódulos sospechosos. Derrame pleural derecho de moderada cuantía. No se observa neumotórax. Corazón de tamaño normal, sin derrame pericárdico. Grandes vasos mediastínicos de trayecto y calibre normales. No se observan linfonodos mediastínicos aumentados de tamaño. Catéter venoso central yugular derecho, con extremo distal en aurícula derecha. No se identifican lesiones óseas de aspecto agresivo.

Impresión:
Moderado derrame pleural derecho. Condensación con componente atelectásico en los segmentos pulmonares descritos.